Informe de TC de tórax
Descripción de hallazgos: Examen técnicamente adecuado, con alta densidad del tronco pulmonar. Defecto de llene intraluminal bilateral parcial desde ambas arterias pulmonares hacia distal, comprometiendo todas las ramas hacia distal de forma parcial, con mayor compromiso de las ramas lingular y basales derechas, asociados a signos de sobrecarga ventricular derecha, con rectificación del septo y relación VD/VI de 1,8. Tronco de la arteria pulmonar mide 20 mm de calibre. Aorta de calibre conservado, permeable, con mínimas placas de ateroma calcificadas. Corazón de tamaño normal. No se observan linfonodos mediastínicos, hiliares ni axilares aumentados de tamaño. No se identifica derrame pleural ni pericárdico. En el parénquima pulmonar no se observan focos de condensación ni nódulos pulmonares. Tráquea y bronquios principales permeables. No se observan lesiones óseas traumáticas ni destructivas.
Impresión diagnóstica: Tromboembolismo pulmonar bilateral multisegmentario, con signos de sobrecarga ventricular derecha.